Tomografía computada de tórax
Hallazgos: No se observan defectos de llene sugerentes de trombos. Arteria pulmonar mide 22 mm. Cámaras cardiacas de tamaño normal. Árbol tráqueo-bronquial principal permeable con tubo endotraqueal a 25 mm de la carina. Esófago con sonda en su interior. Leve enfisema pulmonar centrolobulillar. Pequeña opacidad nodular con pequeños nódulos centrolobulillares adyacentes, en el lóbulo superior izquierdo. Nódulo subpleural de 5 mm. en el segmento anterior del LSD. Disminución significativa de volumen del lóbulo medio con un nódulo de 5 mm. Nódulo subpleural en relación a la cisura menor, de 4 mm. Cisura accesoria de la ácigos como variante anatomica. Se observa derrame pleural bilateral leve. Fracturas costales múltiples bilaterales.
Impresión diagnóstica: Examen negativo para TEP. Nódulos pulmonares de naturaleza indeterminada. Atelectasia parcial del lóbulo medio. Pequeño foco de aspecto inflamatorio en el lóbulo superior izquierdo. Derrame pleural leve bilateral.